Tomografía computada de tórax

Antecedentes:
Enfermedad pulmonar intersticial difusa.

Descripción de hallazgos:
Tráquea y bronquios de calibre normal, permeables. Moderado engrosamiento intersticial reticular bilateral de predominio periférico. Leve vidrio esmerilado asociado de predominio en ambas bases. Bronquiectasias en los segmentos del lóbulo medio, segmento basal de ambos lóbulos inferiores y segmento lingular. Los cortes en espiración no demuestran atrapamiento aéreo Granuloma calcificados de 4 mm en lóbulo superior izquierdo. Superficies pleurales normales. Corazón de tamaño normal. Calcificación en arterias coronarias. Arteria pulmonar de 25 mm. Aorta de calibre y trayecto normal, con placas de ateroma calcificadas en las paredes. Tronco vasculares supraaórticos de calibres conservados. Vena cava superior sin lesiones. No se identifican adenopatías mediastínicas ni axilares. Linfonodo paratraqueal derecho de 6 mm. Pared del tórax continua. Lesión grasa de 20 mm en plano intermuscular pectoral izquierdo. No se identifican lesiones óseas destructivas. Cambios degenerativo de la columna dorsal.

Impresión:
Enfermedad pulmonar intersticial difusa con incipientes áreas de fibrosis. Patrón de probable UIP Ateromatosis aortocoronaria. Lesión de estirpe lipomatoso en plano intermuscular pectoral izquierdo.